Hallazgos: Árbol tráqueo-bronquial principal permeable. Pulmones bien insuflados, sin imágenes de condensación ni nódulos. Banda atelectásica lingular superior. Grandes vasos mediastínicos de trayecto y calibre normal. Placas de ateroma en arco aórtico. No se observa derrame pleural ni pericárdico. No se observa linfonodos mediastínicos aumentados de tamaño. Corazón de tamaño normal. Espondilosis dorsal. Cambios quirúrgicos en la pared torácica y axilar izquierda.
Impresión: Examen sin hallazgos sugerentes de diseminación secundaria en el tórax. Ateromatosis aórtica.